Informe de TC de tórax
Antecedentes: Obs tromboembolismo pulmonar.
Hallazgos: Adecuado contraste de la arteria pulmonar y sus ramas. No se observa trombos. Tronco arterial pulmonar de calibre normal. Cámaras cardíacas de tamaño conservado. No se observa derrame pericárdico. Aorta torácica permeable y de calibre normal. No se identificaron adenopatías ni derrame pleural. Vía aérea principal permeable. No se observa focos de condensación ni nódulos pulmonares de morfología sospechosa. Nódulo de 4 mm en el lóbulo medio. No se observa lesiones óseas de carácter agresivo. Secuela de fractura del tercer arco costal derecho. Examen. Sin evidencia de tromboembolismo pulmonar.